Tomografía computada de tórax
Hallazgos: Tráquea y bronquios principales permeables. No se observan focos de condensación. Persiste nódulo subpleural subsólido de 9 mm, con componente sólido de 5 mm en el segmento superior del lóbulo inferior derecho (imagen 132), que no ha variado en morfología, tamaño o componentes. No han aparecido otros nódulos. Sin derrame pleural. Grandes vasos mediastínicos de trayecto y calibre habitual. Corazón de tamaño normal, sin derrame pericárdico. No se observan linfonodos mediastínicos ni hiliares mayores a 10 mm. Estructura ósea sin lesiones de aspecto agresivo.
Impresión diagnóstica: Nódulo subsólido del lóbulo inferior derecho, sin cambios.